Informe de TC de tórax

Hallazgos:
Árbol tráqueo-bronquial principal permeable. Grandes vasos mediastínicos de trayecto y diámetro normal. Ateromatosis cálcica aórtica. Pulmones hipoinsuflados. A nivel de lóbulo inferior derecho se observan bronquiectasias cilíndricas y un extenso compromiso parenquimatoso, ovalado, con nivel hidroaéreo, que impresiona desplazar los vasos, de aproximadamente 9.8 x 7.1 x 8.2 cms en los ejes transversal, antero posterior y céfalocaudal, asociado a vidrio esmerilado adyacente. Severo enfisema paraseptal y centrolobulillar, de predominio en lóbulos superiores, con formación de algunas bulas de hasta 40 mm en lóbulo medio. Nódulo calcificado de 3 mm en la cisura izquierda. Nódulo sólido de 2 mm en el segmento anteromedial del LII. Moderado derrame pleural derecho, de aspecto loculado en el lóbulo superior. No se observa derrame pleural a izquierda. . Linfonodos mediastínicos aumentados de tamaño, paratraqueales, subcarinales, ventana aorto pulmonar y prevasculares, el mayor de 14 mm paratraqueal derecho Corazón de tamaño normal.No hay derrame pericárdico.

Impresión:
Extenso foco de condensación del lóbulo inferior derecho, con nivel hidroaéreo, que podría corresponder a un absceso pulmonar o una bula infectada, asociado a adenopatías mediastínicas. Moderado derrame pleural derecho, de aspecto loculado en el lóbulo superior. Severo enfisema paraseptal y centrolobulillar. Nódulo sólido en el segmento anteromedial del LII, indeterminado. Nódulo calcificado en la cisura izquierda. Ateromatosis cálcica aórtica. Se sugiere complementar estudio con TC con uso de medio de contraste ev.